TC de tórax

Hallazgos:
Vía aérea traqueo bronquial permeable. No se identifican condensación ni nódulos. Superficies pleurales lisas. Tamaño de corazón normal. Pericardio sin alteraciones. Grandes vasos mediastínicos de calibre conservado. Tronco de la arteria pulmonar mide 24 mm. No se observan linfonodos mediastínicos aumentados de tamaño. Esqueleto óseo sin alteraciones.

Impresión:
Examen sin hallazgos patológicos.